Hallazgos: Árbol tráqueo-bronquial principal permeable. Grandes vasos mediastínicos de trayecto y calibre normal. Pulmones bien insuflados, sin imágenes de condensación. Nódulo de 7 mm en segmento superior de LII, con calcificaciones centrales, sin cambios respecto a examen previo. No se observa derrame pleural. No se observa linfonodos mediastínicos aumentados de tamaño. Corazón de tamaño normal.
Impresión diagnóstica: Nódulo pulmonar de aspecto benigno (calcificaciones centrales) estable en morfología y tamaño